Tomografía computada de tórax
Hallazgos: Arteria pulmonar y sus ramas lobares y segmentarias permeables, de calibre y trayecto conservados, alcanza los 24 mm de diámetro. A nivel de la rama segmentaria apico-posterior del lóbulo superior izquierdo se observa contenido endoluminal hipodenso que dilata levemente la arteria que impresión corresponder a trombo. En relación al origen de la aorta, post-valvular, se identifica dilatación que alcanza los 7.7 cm de diámetro, asociado a flap de disección, llegando hasta el origen de la arteria subclavia, la que nace del lumen verdadero. No se aprecia extravasación evidente de medio de contraste. Gruesas placas ateromatosas cálcicas aórticas y de vasos mesentéricos, los que se encuentran permeables. Cavidades cardíacas de características habituales. No se observa derrame pericárdico. No observo linfonodos mediastínicos aumentados de tamaño. Tráquea y bronquios principales permeables. Oclusión de los bronquios segmentarios basales derechos, asociados a la presencia de condensación de los segmentos basales del lóbulo inferior derecho. Pulmones regularmente expandidos, no se observan nódulos evidentes. No se observa derrame pleural. Placas pleurales calcificadas bilaterales Ascenso del hemidiafragma derecho.
Impresión: Imagen compatible con trombo a nivel de la rama apicoposterior del lóbulo superior izquierdo. Disección aórtica tipo A asociado a aneurisma de la aorta ascedente . Ateromatosis aórtica y de vasos mesentéricos. Condensación atelectasia de los segmentos basales del lóbulo inferior derecho. Placas pleurales bilaterales sugerentes de exposición a asbesto